Hallazgos:
Tráquea y bronquios permeables. Leve derrame pleural bilateral, mayor a izquierda. atelectasia pasiva en ambos lóbulos inferiores asociado al derrame. Focos de aumento de atenuación en vidrio esmerilado en los lóbulos superiores, inespecíficos. Grandes vasos del mediastino de trayecto y calibre conservado. Corazón de tamaño normal. No se observan adenopatías hiliares o mediastínicas. Sonda enteral avanzada al abdomen.

Impresión:
Derrame pleural bilateral asociado a atelectasia pasivas de los lóbulos inferiores. Focos de vidrio esmerilado en lóbulos superiores, inespecíficos, posiblemente de origen inflamatorio.